TC de tórax

Descripción de hallazgos:
Derrame pleural bilateral laminar a derecha y de moderada cuantía a izquierda. Condensación del lóbulo inferior izquierdo comprometiendo fundamentalmente el segmento basal posterior y segmento basal lateral. Pequeños focos de condensación nodulares en el segmento lateral del lóbulo medio y en el segmento basal anterior del lóbulo inferior derecho, el primero de ellos con pequeña cavitación central. Nódulos de 9 y 8 mm. de diámetro en el segmento anterior del lóbulo superior izquierdo, con centro hipodenso. Pequeño focos de condensación periferico en el segmento ápico posterior del lóbulo superior izquierdo. Árbol tráqueo bronquial principal permeable. Signos sugerentes de espondilodicitis en el segmento T8-T9. Ateromatosis cálcica aórtica.